Informe de TC de tórax

Descripción de hallazgos:
Árbol traqueobronquial permeable y de calibre normal. Nódulo sólido de 6 mm en segmento posterior del LSD (129) y otro de 4 mm en segmento apicoposterior izquierdo (145). En LSI se observa otros pequeños nódulos inespecíficos menores de 3 mm. Imagen aislada de enfisema centroacinar en lóbulo inferior derecho. Banda atelectásica basal posterior izquierda. No se observa focos de condensación ni vidrio esmerilado. Corazón y grandes vasos de aspecto normal. Tronco de la arteria pulmonar mide 25 mm. Arteria coronaria izquierda con calcificaciones en su origen. Arco aórtico y aorta abdominal con calcificaciones en su pared. Pericardio de aspecto normal. No se observa derrame pleural. Linfonodos mediastínicos, hiliares y axilares menores de 10 mm. Pared torácica sin lesiones traumáticas ni infiltrativas. Tiroides de tamaño y atenuación normal.

Impresión:
Sin hallazgos compatibles con neumonía COVID 19. Nódulos pulmonares sólidos subcentimétricos de naturaleza indeterminada.. Ateromatosis cálcica aórtica.